Tomografía computada de tórax
Descripción de hallazgos: Árbol traqueo-bronquial principal permeable. Pulmones adecuadamente insuflados. Múltiples focos condensantes y opacidades parcheadas en vidrio esmerilado, de distribución peribroncovascular y periférica, que comprometen todos los lóbulos pulmonares, siendo mayor en segmentos posteriores basales. Bandas parenquimatosas en lóbulos inferiores. Superficies pleurales y pericardio sin alteraciones. Corazón de tamaño normal. Grandes vasos mediastínicos de trayecto y calibre normales. Pequeña placa calcificada en el arto aórtico. Adenopatías paratraqueal infeiror derecha, subaórtica y subcarinales de hasta 12 mm. Esqueleto torácico sin lesiones infiltrativas ni traumáticas.
Impresión: Hallazgos tomográficos altamente sugerentes de neumonía por COVID-19. Adenopatías mediastínicas, de aspecto reactivo.